TC de tórax

Hallazgos:
Los dos nódulos pulmonares del lóbulo inferior izquierdo no presentan cambios de tamaño ni morfología. Uno de los nódulos visibles en el lóbulo inferior derecho ya no se observa, posiblemente correspondía a impactación mucosa de la vía aérea. El otro nódulo permanece sin variaciones. No han aparecido otros nódulos. No se observan focos de condensación. Superficies pleurales normales. Grandes vasos de configuración y calibre conservado. Corazón de tamaño normal. No se observan linfonodos hiliares o mediastínicos aumentados de tamaño.

Impresión:
Control nódulos pulmonares sin cambios al comparar con estudio previo. Uno de los nódulos ya no es visible.